Informe de TC de tórax
Hallazgos: Se explora dirigidamente el territorio de la arteria pulmonar y sus ramas principales, logrando buena opacificación. No se identifican defectos de llene endoluminales en el árbol arterial pulmonar sugerentes de tromboembolismo. Tronco de la arteria pulmonar pulmonar de 25 mm. Corazón de tamaño normal. Calcificaciones en vasos coronarios. Cambios postquirúrgicos de cirugía de revascularización miocárdica con puente aortocoronario y LIMA. Cerclajes esternales en buena ubicación y continuos, clips quirúrgicos en mediastino, stents coronarios y electrodo epipericárdico. No se han agregado imágenes de condensación, derrame pleural ni neumotórax. No se identifican adenopatías mediastínicas ni axilares. Discreta impregnación renal izquierda, que puede corresponder a realce parenquimatoso inicial. Nefrolitiasis bilateral.
Impresión diagnóstica: Examen sin evidencias de tromboembolismo pulmonar. Resto del estudio sin cambios.